Informe de TC de tórax
Descripción de hallazgos: Tubo traqueal bien posicionado. Tráquea y bronquios principales permeables. Respecto al estudio previo se ha repermeabilizado el bronquio del lóbulo inferior izquierdo. Se ha hecho evidente consolidación lobar del lóbulo inferior izquierdo, y múltiples focos parcheados de relleno alveolar en el lóbulo inferior derecho y lóbulo superior izquierdo. Moderado derrame pleural bilateral, no encapsulado, que ha aumentado con respecto al estudio previo. Aorta y arteria pulmonar de calibre normales, corazón de tamaño normal. Sonda enteral por esófago torácico con extremo distal dirigido al estómago. Vía venosa central yugular derecha con extremo en vena cava superior.
Impresión: Extensa consolidación multifocal de predominio en lóbulo inferior izquierdo con progresión respecto a estudio previo. Derrame pleural bilateral, que ha aumentado.